TC DE TÓRAX

HALLAZGOS:
Árbol traqueo-bronquial principal permeable. Leve enfisema paraseptal en ambos ápices. No se observan imágenes de condensación ni nódulos sospechosos. Superficies pleurales y pericardio sin alteraciones. Corazón de tamaño normal. Esófago torácico sin alteraciones evidentes por este método. Grandes vasos mediastínicos de trayecto y diámetro normales. No se observan linfonodos mediastínicos aumentados de tamaño. Esqueleto torácico sin evidencias de lesiones traumáticas ni infiltrativas.

IMPRESIÓN DIAGNÓSTICA:
Leve enfisema pulmonar.